Descripción de hallazgos:
Adecuado contraste arteria pulmonar y ramas principales. No se observa defectos de llene sugerentes de trombos. El tronco de la arteria pulmonar mide aproximadamente 50 mm, asociado a dilatación de las ramas pulmonares centrales y segmentarias. Corazón aumentado de tamaño, con una relación VD -VI menor a 1. Aorta torácica permeable y de calibre conservado, con placas de ateroma parietales parcialmente calcificadas. Linfonodos mediastínicos aumentados de tamaño, sin variaciones significativas. Vía aérea principal permeable. Respecto a estudio previo, han disminuido significativamente las imágenes de condensación bilaterales descritas, persistiendo algunos focos de relleno alveolar periféricos y atelectasias subsegmentarias bilaterales. Engrosamiento septal y del intersticio axial, de predominio en lóbulos inferiores, asociado a algunas opacidades parenquimatosas en vidrio esmerilado. Leve derrame pleural izquierdo. No se observa neumotórax. Leve cantidad de líquido pericárdico y en el mediastino anterior a izquierda. Esternotomía media con alambres de cerclaje continuos.

Impresión:
Examen sin evidencias de tromboembolismo pulmonar. Severa dilatación del tronco de la arteria pulmonar y ramas principales, compatibles con hipertensión pulmonar. Algunos signos de edema pulmonar. Leve derrame pleural izquierdo. Cardiomegalia.